DESCRIPCIÓN DE HALLAZGOS: Reservorio de quimioterapia en región pectoral derecha con extremo distal en vena cava superior. Tráquea y bronquios principales permeables, de calibre normal. Imágenes polipoideas endoluminales en tráquea y bronquios, sugerentes de secreción mucosa. Enfisema paraseptal sustancial en ápices pulmonares constituyendo algunas bulas de hasta 20 mm y enfisema centrolobulillar moderado, de predominio en lóbulos superiores. Sin condensación, nódulos, derrame pleural ni neumotórax. No se observa linfonodos mediastínicos mayores de 10 mm. Corazón de tamaño normal. Dilatación de la raíz aórtica, con un diámetro de aproximadamente 43 mm en la región sinusal. Ateromatosis calcificada en arco aórtico. Cambios degenerativos de columna vertebral. Esqueleto torácico sin lesiones infiltrativas. Muy pequeños nódulos tiroideos hipodensos.
IMPRESIÓN: Estudio sin evidencia de diseminación. Enfisema pulmonar. Dilatación de la raíz aórtica y ateromatosis aórtica.